Tomografía computada de tórax
Descripción de hallazgos: En el terrritorio vascular pulmonar no se observan defectos de llene que sugieran tromboembolismo. El tronco de la arteria pulmonar principal mide 25 mm. Corazón de tamaño normal. La relación ventrículo derecho-ventrículo izquierdo es menor de 1. Aorta torácica de trayecto y calibre conservado. Linfonodos mediastínicos normales. Tráquea y bronquios pemeables. Engrosamiento bronquial bilateral. En ambos pulmones se observan múltiples nódulos pequeños en vidrio esmerilado, de distribución centrolobulillar. Se observan nódulos de mayor tamaño en los siguientes segmentos: Apical del lóbulo superior derecho: dos nódulos de 4 y 10 mm de diámetro. Lóbulo medio: 2 nódulos de 6 y 12 mm. Apico posterior del lóbulo superior izquierdo: Nódulo periferico de 7 mm. No se observan focos de consolidación pulmonar. Superficies pleurales normales.
Impresión: Examen negativo para tromboembolismo pulmonar. Las alteraciones visualizadas en el parénquima pueden ser secundarias a un compromiso infeccioso o infiltración leucémica del parénquima.